TC de tórax
Descripción de hallazgos: Tráquea y bronquios principales permeables. Pulmones sin focos de condensación. No han aparecidos nódulos de aspecto sospechoso. Atelectasias subsegmentarias en el LM y língula. Superficies pleurales sin alteraciones. Corazón de tamaño normal, no se identifica derrame pericárdico. Grandes vasos mediastínicos de trayecto y calibre normales. No se observan linfonodos mediastínicos ni axilares aumentados de tamaño. Esqueleto torácico sin lesiones traumáticas ni infiltrativas evidentes. Persiste nódulo calcificado tiroideo izquierdo, sin cambios.
Impresión diagnóstica: Examen sin hallazgos de diseminación torácica.